Tomografía computada de tórax
Descripción de hallazgos: Vía aérea principal permeable. Opacidades en vidrio esmerilado y de relleno alveolar peribroncovasculares en lóbulo superior derecho y língula y periféricas en segmento lateral del lóbulo medio y segmento basal anterior del lóbulo inferior derecho. No se observa derrame pleural. Grandes vasos mediastínicos de calibre y trayecto conservados. Corazón de tamaño normal. Linfonodos mediastínicos de tamaño normal.
Impresión: Opacidades en vidrio esmerilado y de relleno alveolar pulmonares bilaterales, posiblemente de naturaleza inflamatoria- infecciosa.